Informe de TC de tórax

Descripción de hallazgos:
Se logra adecuado contraste a nivel de arteria pulmonar y ramas segmentarias. No se observan defectos de llene sugerentes de trombos. Arteria pulmonar de calibre normal. Corazón aumentado de tamaño a expensas de VI, sin desviación septal y con relación VD/VI menor a 1. Árbol tráqueo-bronquial principal permeable. Grandes vasos mediastínicos de trayecto y calibre normal. Disminución de volumen de pulmón derecho, con áreas de aspecto cicatricial , y bronquiectasias y bronquioloectasias por tracción, predominantemente en LSD. Opacidad focal de aspecto nodular, de aproximadamente 2,5 cm en el segmento basal posterior del LII, con broncograma aéreo. Derrame pleural bilateral leve. Enfisema centrolobillar y paraseptal leve. Se observa linfonodos mediastínicos aumentados en números y tamaño, de hasta 12 mm en espacio paratraqueal inferior izquierdo.

Impresión diagnóstica:
Examen negativo para tromboembolismo pulmonar. Derrame pleural bilateral. Enfisema pulmonar. Áreas de aspecto cicatricial asociado a brronquiectasias a derecha. Foco de condensacion nodular en el lobulo inferior izquierdo. En el diagnóstico diferencial considerar foco infeccioso vs neoplasia. Adenopatías mediastínicas